TC DE TÓRAX

HALLAZGOS:
Tráquea y bronquios principales permeables. No se observan focos de consolidación pulmonar, derrame pleural ni neumotórax. Nódulos sólidos de 2 mm y 3 mm en segmento posterior del LSD (Imagen 88), de 3mm en segmento anterior de LSD ( Imagen 104), de 3mm en LM (Imagen 159), de 3mm en segmento medial del LID (imagen 234), de 2mm en segmento anterior de LSI (Imagen 91) Nódulo subsólido de aproximadamente 2 mm en segmento posterior de LSD (Imagen 86), de 3mm en segmento posterior de LSD (Imagen 116) En segmento superior del LII, se observa imagen nodular de aproximadamente 4mm de bordes cóncavos, sugerente de linfonodo intraparenquimatoso. Opacidades lineares subpleurales en segmentos posteriores de ambos lóbulos inferiores, probablemente hipoventilatorias. Engrosamiento pleural apical bilateral, de aspecto residual, resto de superficie pleural sin alteraciones. Superficie pericárdica sin alteraciones. Corazón de tamaño normal. Dilatación de la aorta ascendente de hasta 44mm y del tronco pulmonar de hasta 30 mm. Resto de grandes vasos mediastínicos de aspecto normal. Ateromatosis aortica, coronaria y de tronco braquiocefálico derecho. Adenopatía subaórtica de 1 cm. No se observan otras adenopatías mediastínicas aumentadas de tamaño. Nódulo tiroideo derecho con presencia de calcificaciones en su interior de 23 mm. Cambios degenerativos en columna dorsal y articulaciones glenohumerales. No se observan imágenes sugerentes de infiltración ósea.

IMPRESIÓN:
Pequeños nódulos pulmonares no mayores de 3 mm, inespecíficos. Dilatación de la aorta ascendente. Leve dilatación de arteria pulmonar. Ateromatosis aorto-coronaria. Nódulo tiroideo derecho.